TC de tórax

Descripción de hallazgos:
Se observa imágenes de enfisema paraseptal y centrolobulillar en ambos pulmones distribuidos preferentemente en los lóbulos superiores. Bronquiectasias cilíndricas en ambos lóbulos superiores y lóbulo medio, con impactación mucosa de algunos bronquios. El árbol traqueobronquial principal se observa permeable. En el mediastino medio se observa linfonodos paratraqueales izquierdos y prevasculares aumentados de tamaño de aproximadamente 16 a 17 mm de diámetro. Linfonodo subcarinal calcificado. Grandes vasos mediastínicos sin alteraciones salvo algunas placas calcificadas en las paredes aórticas. Cámaras cardiacas de tamaño normal. Hernias diafragmáticas posteriores. Angiomiolipoma en el polo superior del riñón izquierdo de aproximadamente 16 mm de diámetro.